Hallazgos: Árbol traqueo-bronquial principal permeable. Pequeños focos de condensación en segmento apicoposterior del lóbulo superior izquierdo y basales del lóbulo inferior izquierdo. Nódulos centrolobulillares bilaterales, en mayor medida en el LSI , algunos con configuración en árbol en brote. No se observa derrame pleural. Corazón de tamaño normal. No se observa derrame pericárdico. Grandes vasos mediastínicos de trayecto y calibre normales. Ateromatosis cálcica de la aorta y troncos supraaórticos. No se observan adenopatías mediastínicas. Fractura por aplastamiento del cuerpo vertebral T5 con presencia de erosiones y fragmentos óseos en los cuerpos vertebrales T5 y T6, asociado imagen de colección subperióstica de aproximadamente 50 x 40 mm en relacion al espacio discal T5-T6.
Impresión: Pequeños focos de condensación y densidades centrolobulillares compatibles con origen inflamatorio infeccioso. Las alteraciones descritas a nivel de T5-T6 puede estar en contexto de una espondilodiscitis por TBC.